Hallazgos:
Tráquea y bronquios principales permeables. Bronquiectasias cilíndricas asociadas a disminución de volumen pulmonar del lóbulo superior izquierdo, evidencia de atelectasia cicatricial parcial del segmento inferior de la língula y apical posterior del lóbulo superior. La adquisición en espiración muestra extenso atrapamiento aéreo en el pulmón izquierdo, no observo colapso traqueobronquial proximal. Pleura, pericardio sin alteraciones. Corazón y vasos mediastino de calibre y configuración habituales.

Impresión:
Alteración de la vía aérea caracterizada por elementos de bronquiolitis constrictiva, y atelectasia cicatricial parcial del campo pulmonar izquierdo.